INFORME DE TC DE TÓRAX
HALLAZGOS: Valoración del parénquima pulmonar limitada por artefacto de movimiento respiratorio y adquisición en espiración. Árbol traqueo-bronquial principal permeable. No se observan imágenes de condensación pulmonar. Granuloma calcificado de 5 mm en segmento anterior de lóbulo superior derecho. Leve derrame pleural bilateral. Superficies pleurales y pericardio sin alteraciones. Corazón de tamaño normal. Defecto de llene de las ramas arteriales de los segmentos basales posterior, lateral y anterior del lóbulo inferior derecho, compatible con tromboembolismo, sin alteraciones parenquimatosas secundarias, ni signos de sobrecarga ventricular derecha. El resto de grandes vasos mediastínicos de calibre y trayecto conservado. Algunas calcificaciones parietales del arco aórtico y aorta descendente. Catéter venoso subclavio derecho con extremo distal en vena cava superior. Linfonodo calcificado paratraqueal bajo derecho. No se observan adenopatías mediastínicas Cambios degenerativos en la columna dorsolumbar. No se observan lesiones óseas infiltrativas evidentes.
IMPRESIÓN DIAGNÓSTICA: Tromboembolismo pulmonar agudo de arterias segmentarias de lóbulo inferior derecho. Derrame pleural bilateral laminar.